Descripción de hallazgos: Árbol traqueobronquial principal permeable. Se mantienen sin cambios los pequeños nódulos del lóbulo medio, no mayores de 3 mm. No han aparecido otros nódulos. No se identifican focos de condensación. No se observa derrame pleural ni neumotórax. Corazón levemente aumentado de tamaño por dilatación del VD. No se observa derrame pericárdico. Grandes vasos mediastínicos de calibre normal. No se observan adenopatías mediastínicas. No se observan lesiones óseas de aspecto agresivo. Pequeña hernia hiatal. Clips quirúrgicos en anastomosis esófago-enteral. Reservorio de quimioterapia en región pectoral derecha, con extremo distal de catéter en aurícula derecha.
Impresión: Examen sin evidencia de diseminación torácica. Dilatación ventricular derecha.